Hallazgos:
Árbol tráqueo-bronquial principal permeable. Grandes vasos mediastínicos de trayecto y calibre normal. Pulmones bien insuflados, sin sombras de condensación. Nodulo periferico de 3 mm en el segmento superior del lobulo inferior derecho. No se observa derrame pleural. No se observa linfonodos mediastínicos aumentados de tamaño. Corazón de tamaño normal. Pequeña hernia hiatal paraesofagica

Impresión:
Hernia hiatal paraesofagica. Pequeño nodulo pulmonar de naturaleza indeterminada.